TC de tórax
Hallazgos: Tráquea, bronquio fuente izquierdo, rama interlobar para el lóbulo inferior derecho y ramas izquierdas permeables. Masa pulmonar espiculada y heterogénea de localización central y límites imprecisos en el lóbulo superior derecho que amputa el bronquio lobar superior y sus ramas segmentarias, se extiende hacia la periferia y termina disminución parcial del volumen lobar. La lesión descrita contacta estructuras vasculares del hilio sin amputarlas, comprometiendo la arteria pulmonar derecha, ramas arteriales bronquiales para del lóbulo superior derecho, la vena pulmonar superior derecha y vena cava superior. Asocia la presencia de numerosos nódulos pulmonares bilaterales de morfología lobulada y distribución al azar, los de mayor tamaño miden hasta 14 mm en língula, lóbulo medio y lóbulo inferior derecho. Además se observa engrosamiento algo irregular de los septos adyacentes a la lesión principal. Conglomerado adenopático en hilio derecho que se confunde con la masa descrita y adenopatías hiliares bilaterales. Bronquiectasia por tracción en lóbulo inferior derecho y nódulo calcificado. Leve enfisema paraseptal y centrolobulillar. Engrosamiento pleural derecho, particularmente en el lóbulo superior y algo menor en el lóbulo inferior. Leve cantidad líquido pericárdico. Corazón de tamaño normal. Calcificaciones en vasos coronarios. Placas ateromatosas hipodensas aórticas y en vasos supraaórticos, con algunas calcificaciones. Esqueleto torácico sin lesiones infiltrativas evidentes. Cambios degenerativos en columna torácica.
Impresión diagnóstica: Hallazgos compatibles con neoplasia primaria pulmonar central del LSD, asociada a la presencia de numerosos nódulos pulmonares bilaterales de aspecto metastásico. Conglomerado adenopático, engrosamiento septal adyacente a lesión principal y engrosamiento pleural derecho, posiblemente en contexto de diseminación secundaria. Leve enfisema pulmonar paraseptal y centrolobulillar. Leve derrame pericárdico. Ateromatosis aortocoronaria y de vasos supraaórticos.